TOMOGRAFÍA COMPUTADA DE TÓRAX
DESCRIPCIÓN DE HALLAZGOS: Respecto a control previo se han resuelto el derrame pleural derecho, no observando derrame residual. En este control no se observa nódulos pleurales. Pericardio fino, sin derrame. Corazón y estructuras vasculares mediastínicas de calibre normal, moderada calcificación aórtica y coronaria. Tráquea y bronquios principales permeables. Pulmones adecuadamente insuflados, no observo foco de condensación. Nódulo cisural de 5 mm en lóbulo inferior derecho (imagen 129) el cual no ha variado. Hernia hiatal de contenido omental, donde se observa algunos pequeños nódulos. No se demostró adenopatías mediastínicas. Fractura flexo compresiva esclerótica de 8º cuerpo vertebral dorsal sin cambios respecto a estudio previo. El lóbulo tiroideo izquierdo exhibe un nódulo hipodenso de 20 mm el cual no ha variado.
IMPRESIÓN DIAGNÓSTICA: Resolución del derrame pleural derecho. Hernia hiatal de contenido omental, con signos de carcinomatosis peritoneal. Nódulo pulmonar indeterminado, estable. Nódulo tiroideo izquierdo. Ateromatosis aórtica y coronaria.